Descripción de hallazgos:
Vía aérea principal permeable. No se observa focos de condensación ni nódulos pulmonares sospechosos. Imágenes aisladas de enfisema centrolobulillar. Bandas atelectásicas bibasales y en la língula. No se observa derrame pleural. Superficies pleurales lisas. Grandes vasos del mediastino permeables y de calibre conservado, con placas de ateroma parcialmente calcificadas aórticas. Corazón de tamaño conservado. No se observa derrame pericárdico. No se observa adenopatías mediastínicas, hiliares ni axilares. Pequeños nódulos hipodensos tiroideos bilaterales. Esqueleto torácico sin lesiones infiltrativas.

Impresión:
Mínimo enfisema pulmonar. Ateromatosis aórtica. Pequeños nódulos tiroideos.